Informe de TC de tórax

Descripción de hallazgos:
Persiste imagen endoluminal en el bronquio intermedio, de 5mm, sin cambios significativos respecto a examen previo. Grandes vasos mediastínicos de trayecto y calibre normal. Tronco de arteria pulmonar de calibre normal, mide 27mm. Pulmones bien insuflados, sin imágenes de condensación. Nódulos pulmonares bilaterales, de hasta 12mm, sin cambios significativos respecto a examen previo. No se observa derrame pleural. Adenopatías mediastínicas e hiliares bilaterales, la adenopatia hiliar derecha mide 27 mm versus 24 mm en examen previo. La adenopatia subcarinal mide 15 mm. (14 mm en previo) Corazón de tamaño normal. No se observa derrame pericárdico.

Impresión diagnóstica:
Control de Ca. de células renales, nódulo endobronquial y nódulos pulmonares sin cambios. Adenopatías hiliares y mediastínicas de leve mayor tamaño.